INFORME DE TC DE TÓRAX

HALLAZGOS:
Estudio limitado por artefacto de movimiento, en este contexto: Aorta torácica de calibre y trayecto conservados en todos sus segmentos. Pequeñas placas de ateroma calcificadas en arco y segmentos ascendente y descendente de la aorta torácica. Ateromatosis de las arterias coronarias. Dilatación del tronco de la arteria pulmonar, que mide hasta de 40 mm de calibre. Corazón de tamaño normal. Algunos linfonodos mediastínicos para-traqueales, para-aórticos e hiliares bilaterales de hasta 8 mm. Superficies pleurales y pericardio sin alteraciones. Árbol traqueo-bronquial principal permeable, de paredes engrosadas en forma difusa. Pulmones parcialmente insuflados, con bandas atelectásicas bibasales, sin imágenes de condensación. Se observan algunos nódulos pulmonares sólidos bilaterales, el de mayor tamaño mide 6 mm , en el LSD. Los restantes nódulos son menores de 5 mm. Leve enfisema pulmonar centrolobulillar. Fracturas costales derechas antiguas. En cortes visibles de abdomen se observa disminución difusa del grosor parenquimatoso y tamaño renal derecho En el riñón izquierdo se aprecian 2 lesiones hipervasculares, de aspecto neoplásico, en el polo inferior y tercio medio, miden 34 x 25mm y 29 x 22mm respectivamente. Quistes renales bilaterales de hasta 28mm. Contenido denso en porción declive de la vesícula biliar.

IMPRESIÓN:
Ateromatosis aórtica y de arterias coronarias. Dilatación del tronco de la arteria pulmonar. Enfisema pulmonar. Nódulos pulmonares bilaterales, de naturaleza indeterminada. Linfonodos mediastínicos de aspecto inespecífico. Fracturas costales derechas antiguas. Masas renales izquierdas de aspecto neoplásico, considerar cáncer de células renales como primera posibilidad. Atrofia renal derecha y quistes renales bilaterales. Barro biliar y/o microlitiasis.